Tomografía computada de tórax

Hallazgos:
Árbol traqueo-bronquial principal permeable. Pulmones sin imágenes de condensación ni nódulos sospechosos. Superficies pleurales y pericardio sin alteraciones. Corazón de tamaño normal. Calcificaciones coronarias Grandes vasos mediastínicos de trayecto y calibre normales. Leve ateromatosis aórtica y de vasos supraaórticos. No se observan linfonodos mediastínicos aumentados de tamaño. Espondilosis dorsal multisegmentaria..

Impresión:
Estudio de torax sin hallazgos que consignar.